Tomografía computada de tórax
Hallazgos: El tronco de la arteria pulmonar mide de 29 mm. Se aprecian defectos oclusivos en la rama para lóbulo superior derecho, y defectos suboclusivos en el resto de ramas lobares de ambos pulmones, que se extienden a la ramas segmentarias y subsegmentarias. Corazón aumentado de tamaño, con dilatación de VD y rectificación del septo interventricular. Derrame pleural leve cuantía bilateral. Pulmones escasamente insuflados, vía aérea central permeable. Atelectasia pasiva de segmentos basales de ambos lóbulos inferiores. Fenómenos degenerativos disco vertebrales dorsales, no observo lesión ósea traumática ni destructiva.
Impresión: Tromboembolismo pulmonar de alta carga embólica. Signos de sobrecarga del VD. Leve derrame pleural bilateral.